TC de tórax
Hallazgos: Artefacto de movimiento e hipoinsuflación pulmonar. Vía aérea central principal permeable. Focos de condensación - atelectasias en segmentos basales de ambos lóbulos inferiores, con mayor compromiso en segmentos basales posteriores. Opacidades en banda en língula y lóbulo medio, posiblemente atelectásicas. Corazón de tamaño normal. Leve derrame pericárdico y pleural bilateral. Grandes vasos mediastínicos de calibre conservado. Adenopatías axilares y retropectorales bilaterales de hasta 15 mm. Pequeñas adenopatías mediastínicas, una prevascular de 7 mm y paratraqueales derechas de hasta 11 mm. Aumento atenuación del tejido adiposo mediastínico, de aspecto edematoso. Esqueleto torácico sin lesiones destructivas evidentes.
Impresión: Focos de condensación - atelectasia en ambos lóbulos inferiores. Leve derrame pericárdico y pleural bilateral. Numerosas adenopatías axilares y retropectorales bilaterales, y pequeñas mediastínicas.